Informe de TC de tórax

Descripción de hallazgos:
Árbol tráqueo bronquial principal permeable. No se observa focos de condensación. En el segmento basal medial derecho, adyacente a osteofitos vertebrales, se observa una opacidad focal reticular asociada a una bronquiectasia, posiblemente secundaria a cambios degenerativos óseos. Nódulo de 4 mm en la língula, contactando una la vena para este segmento, posiblemente un linfonodo. No se observa nódulos de carácter sospechoso. Superficies pleurales y pericardio sin alteraciones. Corazón de tamaño normal. Grandes vasos mediastínicos de calibre y trayecto normales. No se observa linfonodos mediastínicos aumentados de tamaño. Esqueleto óseo sin lesiones destructivas evidentes.

Impresión:
Examen sin hallazgos sugerentes de diseminación en el tórax